TC de tórax

Hallazgos:
Árbol tráqueo-bronquial principal permeable. Grandes vasos mediastínicos de trayecto y calibre normal. Pulmones bien insuflados, sin sombras de condensación. Nódulo de 4 mm en el degmento superior del lóbulo inferior derecho. Nódulos calcificados de: 1.5 mm y 2 mm en el lóbulo superior derecho y otro de 3 mm en lóbulo superior izquierdo No se observa derrame pleural. No se observa linfonodos mediastínicos aumentados de tamaño. Corazón de tamaño normal.

Impresión:
Nódulos calcificados de aspecto benigno bilaterales. Nódulo de naturaleza indeterminada en el lóbulo inferior derecho sin cambios con respecto a tomografía previa.